TC DE TÓRAX
HALLAZGOS: Tráquea y bronquios principales permeables. En el parénquima pulmonar se observa múltiples nódulos bien delimitados de distintos tamaño con distribución al azar y preferente a los lóbulo inferiores, los de mayor tamaño corresponden a un nódulo de 2.9 cm del segmento superior del lóbulo inferior izquierdo, uno de 2,3 cm en el segmento posterior del mismo lóbulo, y uno 2,6 cm en el segmento posterior del lóbulo inferior derecho. No hay derrame pleural ni pericárdico. No se observa adenopatías mediastínicas. Las estructuras vasculares mediastínicas son de calibre normal. Corazón de tamaño normal, no hay alteraciones peri cardiacas.
IMPRESIÓN DIAGNÓSTICA: Múltiples lesiones pulmonares bilaterales compatibles con implantes secundarios.